Descripción de hallazgos: Árbol tráqueo bronquial principal permeable. Engrosamiento bronquial bilateral de predomino la regiones centrales. No se observan focos de condensación. No se observan nódulos mayores de 4 mm. Patrón de atenuación en mosaico que se acentúa en la espiración. Aorta torácica y arteria pulmonar de calibre conservado. Vena cava izquierda persistente como variante, con ausencia tronco venoso braquiocefálico izquierdo. Corazón de tamaño normal. No se observa derrame pleural. Pericardio sin alteraciones. No se identifica linfonodos mediastínicos aumentados de tamaño. Esqueleto torácico sin lesiones óseas traumáticas ni infiltrativas evidentes.
Impresión: Cambios inflamatorios bronquiales. Signos de obstrucción de la vía aérea distal.